Tomografía computada de tórax
Descripción de hallazgos: Vía aérea principal permeable. No se observa imágenes de condensación. No se observa derrame pleural ni neumotórax. Grandes vasos mediastínicos de trayecto y calibre normales, con algunas placas de ateroma parietales aórticas. Corazón de tamaño normal. Linfonodos mediastínicos e hiliares de tamaño normal.
Impresión: Ateromatosis cálcica aórtica. INFORME PACIENTE PROTOCOLO SEGÚN RESIST Lesión Target: No hay. Lesiones no Target: No hay nuevas. Lesiones nuevas: No hay.